DESCRIPCIÓN DE HALLAZGOS:
Arbol traquebronquial principal permeable. Grandes vasos mediastínicos de calibre normal. Imágenes aisladas de enfisema centrilobulillar en lóbulos superiores. Atelectasias subsegmentarias en ambos lóbulos inferiores, el lóbulo medio y el segmento lingular inferior. No se visualiza derrame pleural ni neumotórax. No se observan nódulos pulmonares. No se observan adenopatías mediastínicas. Corazón de tamaño normal. No se observan lesiones óseas toráxicas destructivas.

IMPRESIÓN:
Sin evidencias de diseminación intratorácica de su enfermedad de base.